TOMOGRAFÍA COMPUTADA DE TÓRAX
HALLAZGOS: Tráquea y vía aérea principal permeable, con algunas imágenes de secreciones en el lumen de la tráquea y bronquio fuente izquierdo. No se observan focos de condensación. Engrosamiento septal y del intersticio axial bilateral. Leve derrame pleural bilateral. Aorta permeable, con placa de ateromas parietales. Aumento de calibre de la aorta ascendente de hasta 42 mm. Elongación de troncos supraaórticos. Tronco de la arteria pulmonar es de calibre normal. Corazón globalmente aumentado de tamaño, con crecimiento biauricular. Prótesis valvular aórtica. Calcificaciones en arterias coronarias. Leve derrame pericárdico. Linfonodos mediastínicos de tamaño normal. Catéteres venosos yugular interno y subclavio derecho, con extremo en vena cava superior. Marcapaso en pared torácica anterior izquierda, con electrodo con extremo en ventrículo derecho. Alambres de cerclaje de esternotomía continuos.
IMPRESIÓN: Signos de edema pulmonar. Leve derrame pleural bilateral. Dilatación de aorta ascendente. Cardiomegalia con crecimiento biauricular. Ateromatosis cálcica aórtica y de arterias coronarias.